Informe de TC de tórax
Hallazgos: Árbol traqueo bronquial principal permeable. Enfisema centrolobulillar y paraseptal moderado, sin cambios respecto a estudio previo. Nódulos alargados en lóbulo superior derecho de 4 mm y lóbulo superior izquierdo de 7 mm, sin cambios respecto a estudio previo (imagen 44 - 39). Bandas parenquimatosas retráctil del vértice de aspecto residual sin cambios. No se observan imágenes de condensación ni aparición de nuevos nódulos. Atelectasias escasas bibasales subsegmentarias. Superficie pleural y pericardio sin alteraciones. Corazón de tamaño normal. Grandes vasos mediastínicos de trayecto y calibre normales. No se observa linfonodos mediastínicos aumentados de tamaño. Adenopatía paratraqueal inferior derecha de 11 mm de diámetro, sin cambios. No se observan otros linfonodos mediastínicos aumentados de tamaño. Esqueleto torácico sin lesiones traumáticas ni infiltrativas evidentes. Bocio con extensión intratorácica, sin cambios.
Impresión: Nódulos pulmonares de aspecto indeterminado, sin cambios. Enfisema pulmonar moderado. Resto sin cambios